TC de tórax

Hallazgos:
Vía aérea principal permeable. No se observa focos de condensación ni nódulos pulmonares sospechosos. Atelectasias subsegmentarias bibasales. Nódulo completamente calcificado de 8 mm en el segmento apical del lóbulo superior derecho y pequeños nódulos también completamente calcificados en lóbulo medio y lóbulo superior izquierdo, benignos. Imagen quística pulmonar de 10 mm en la língula, inespecífica. No se observa derrame pleural. Grandes vasos mediastínicos de calibre normal, con calcificaciones parietales aórticas. Corazón de tamaño normal, con extensas calcificaciones en arterias coronarias. Linfonodos mediastínicos de tamaño normal. Linfonodos axilares bilaterales aumentados de tamaño hasta 27 mm a derecha en el eje mayor, aunque de morfología conservada. Tiroides pequeña. Esqueleto torácico sin lesiones destructivas. Imágenes hipodensas en el lóbulo izquierdo hepático de hasta 23 mm, que pueden corresponder a quistes.

Impresión:
Adenopatías axilares. Ateromatosis aortocoronaria.